Tomografía computada de tórax
Descripción de hallazgos: Catéter de quimioterapia subclavio izquierdo con extremo distal en vena cava superior. Árbol tráqueo-bronquial principal permeable. Grandes vasos mediastínicos de trayecto y calibre normal, con algunas placas calcicas parietales en arco áortico. Opacidades lineales en vértice de pulmón izquierdo, asociado a disminución de volumen y bronquiectasias de tracción compatible con secuelas de neumonitis actínica, sin cambios. Pulmones bien insuflados, sin evidencias de condensación. Nódulo calcificados en base derecha de 4.9 mm, sin variación en comparación a examen previo. No se observa derrame pleural. No se observa linfonodos mediastínicos aumentados de tamaño. Corazón de tamaño normal. Mastectomía izquierda.
Impresión: Nódulo pulmonar calcificado, sin variación en comparación a examen previo.